Informe de TC de tórax

Hallazgos:
Examen técnicamente adecuado, con buena opacificación de la arteria pulmonar y sus ramas. No se observa defectos de llenado sugerentes de trombos. Tronco de la arteria pulmonar mide 29 mm. Grandes vasos mediastínicos de trayecto y calibre normal. Placas de ateromas calcificadas parietales aórticas y supraaórticas. Cámaras cardíacas de tamaño conservado, con relación VD/VI normal. Calcificaciones coronarias. Pericardio fino. Persisten adenopatías subaórtica de 11 mm e hiliar inferior de 13 mm, de aspecto reactivo. Ha disminuido el neumomediastino, actualmente es de leve cuantía prevascular y epipericárdico. Superficies pleurales sin alteraciones. Vía aérea central permeable. Similar extensión y densidad de las opacidades en vidrio esmerilado y condensaciones respecto al estudio previo. Elementos fibróticos de enfermedad basal tampoco muestran variaciones significativas. Resto sin cambios que consignar.

Impresión:
Sin evidencia de tromboembolismo pulmonar. Significativa menor extensión del neumomediastino, actualmente de leve cuantía. Compromiso parenquimatoso pulmonar y elementos fibróticos de enfermedad base no muestran variaciones significativas respecto a estudio previo. Resto sin cambios relevantes que consignar.